Tomografía computada de tórax
Hallazgos: Árbol traqueo-bronquial principal permeable. Cambios postquirúrgicos de lobectomía media. No se observan imágenes de condensación. Nódulo sólido de 8 mm en el segmento basal posterior del lóbulo inferior derecho, de mayor tamaño en comparación con estudio previo (5 mm, imagen 192). Septos periféricos en segmento basal lateral del lóbulo inferior derecho, sin cambios. No se observa derrame pleural. Superficie pleural y pericárdica sin alteraciones. Corazón de tamaño normal. Grandes vasos mediastínicos de calibre trayecto normales. No se observa linfonodos mediastínicos aumentados de tamaño. No se observa lesiones óseas seas infiltrativas. Reservorio de quimioterapia en región pectoral derecha, con extremo distal en vena cava superior.
Impresión: Nódulo pulmonar derecho, de mayor tamaño que en examen previo.